Hallazgos:
Árbol traqueo-bronquial principal permeable. Pulmones adecuadamente insuflados, sin imágenes de condensación ni nódulos mayores de 4 mm. Pequeño nódulo calcificado de 2 mm en el segmento anterior de lóbulo superior derecho, benigno. Superficies pleurales y pericardio sin alteraciones. Corazón de tamaño normal. Grandes vasos mediastínicos de trayecto y calibre normales. No se observa linfonodos mediastínicos aumentados de tamaño. Esqueleto torácico sin lesiones traumáticas ni infiltrativas evidentes. Línea no se visualiza la glándula tiroides.

Impresión diagnóstica:
Examen sin hallazgos significativos y sin cambios.